Informe de TC de tórax

Descripción de hallazgos:
Árbol tráqueo-bronquial principal permeable. Pulmones bien insuflados, sin imágenes de condensación. No se observa derrame pleural ni neumotórax. No se observa linfonodos mediastínicos aumentados de tamaño. Grandes vasos mediastínicos de trayecto y calibre normal. Placas de ateroma parietales aórticas y de los troncos supraaórticos, con algunas calcificaciones. Corazón de tamaño normal, sin derrame pericárdico. Cambios postquirúrgicos del tercio distal del esófago. Reservorio de quimioterapia en la pared anterior del tórax a izquierda, cuyo catéter presenta extremo distal en vena cava superior.

Impresión:
Sin evidencias de diseminación torácica. Ateromatosis aórtica y de los troncos supraaórticos.